Tomografía computada de tórax
Descripción de hallazgos: Árbol tráqueo-bronquial principal permeable. Grandes vasos mediastínicos de trayecto y calibre normal. Pulmones bien insuflados con opacidades bilaterales en vidrio esmerilado de distribución broncocéntrica, perihiliar y central. No se observa derrame pleural. No se observa linfonodos mediastínicos aumentados de tamaño. Corazón de tamaño normal.
Impresión diagnóstica: Los hallazgos descritos son compatibles con hemorragia alveolar,